TC de tórax

Hallazgos:
Traquea y bronquios principales permeables. Engrosamiento de las paredes bronquiales y algunos fenómenos de impactación mucosa de la vía aérea periférica. En el lóbulo inferior derecho se identifican dos nódulos sólidos, en segmento superior de 5 mm y en segmento basal posterior de 11 mm. En el lóbulo superior izquierdo se identifican dos nódulos sólidos, en segmento anterior de 11 mm y en segmento ápico-posterior de 3 mm. No se identifican condensaciones. Superficies pleurales lisas. Corazón de tamaño normal. Pericardio sin alteraciones. Grandes vasos mediastínicos de calibre conservado, permeable. El tronco de la arteria pulmonar mide 25 mm. No se identifican linfonodos mediastínicos aumentados de tamaño. Esqueleto óseo sin alteraciones.

Impresión:
Nódulos sólidos pulmonares bilaterales, de naturaleza indeterminada. Pudieran estar en contexto de enfermedad de base.